Hallazgos:
Árbol traqueo-bronquial principal permeable. Pulmones adecuadamente insuflados. Múltiples opacidades en vidrio esmerilado, en todos los lóbulos, con distribución peribroncovascular y periférica. No se observan imágenes de condensación o fibrosis. Se identifican 2 nódulos poligonales de 6 mm de diámetro cisurales-pericisurales en el segmento superior del lóbulo inferior izquierdo, que por su morfología y ubicación podrían corresponder a linfonodos. Superficies pleurales y pericardio sin alteraciones. Corazón de tamaño normal. Grandes vasos mediastínicos de trayecto y calibre normales. Ateromatosis aórtica. No se observan linfonodos mediastínicos aumentados de tamaño. Esqueleto torácico sin lesiones.

Impresión:
Múltiples opacidades en vidrio esmerilado bilaterales, posiblemente residuales, compatibles con el antecedente clínico. Ateromatosis aórtica.